TC de tórax
Descripción de hallazgos: Árbol traqueo-bronquial principal permeable. Se han resuelto las opacidades en vidrio esmerilado subpleurales en el lóbulo superior izquierdo. Persiste una fina banda parenquimatosa. No han aparecido imágenes de condensación ni nódulos sospechosos. Superficies pleurales y pericardio sin alteraciones. Corazón de tamaño normal. Grandes vasos mediastínicos de trayecto y calibre normales. No se observan linfonodos mediastínicos aumentados de tamaño. Esqueleto torácico sin lesiones de aspecto agresivo. Reservorio de quimioterapia región pectoral derecha con extremo distal en vena cava superior. Expansor mamario izquierdo
Impresión diagnóstica: Examen sin evidencia de diseminación torácica primario conocido.